Hallazgos:
Tráquea y bronquios principales permeables. Disminución de las opacidades en vidrio esmerilado perihiliares bilaterales. Ha aumentado el engrosamiento del intersticio axial e interlobulillar liso bilateral. Leve aumento de la cuantía del derrame pleural bilateral. Corazón globalmente aumentado de tamaño. Leve derrame pericárdico. Grandes vasos mediastínicos de trayecto conservado. No se observa categóricos cambios inflamatorios perivasculares. El tronco pulmonar se observa de mayor calibre, sin cambios, mide aproximadamente 36 mm. Placas ateromatosas parcialmente calcificadas del arco aórtico y aorta descendente. Catéter venoso cuyo extremo distal se observa en el atrio derecho. No se observa linfonodos mediastínicos de tamaño aumentado. Sin lesiones óseas traumáticas ni destructivas.

Impresión:
Disminución de las opacidades en vidrio esmerilado laterales y aumento de los signos de congestión pulmonar. Derrame pleural bilateral moderado, de leve mayor cuantía. Leve derrame pericárdico. Cardiomegalia. Ateromatosis aórtica.